Tomografía computada de tórax

Hallazgos:
Vía aérea principal permeable. No se observa focos de condensación ni nódulos pulmonares mayores de 4 mm. Superficies pleurales y pericardio sin alteraciones. Corazón de tamaño normal. Grandes vasos mediastínicos de calibre y trayecto normales. El tronco de la arteria pulmonar mide 22 mm. Masa tiroidea con densidad de partes blandas, con algunas calcificaciones en el lóbulo derecho, homogénea, que se extiende discretamente al mediastino superior, contacta en los planos musculares de la región cervical inferior y determina efecto de masa sobre la tráquea y las estructuras vasculares cervicales adyacentes. Adenopatías prevasculares, paratraqueales superiores derechas y cervicales inferiores bilaterales de hasta 13 mm de diámetro. No se observa adenopatías hiliares. No se observa lesiones óseas destructivas. Secuelas de fracturas en el cuarto arco costal anterior derecho y arcos costales anteriores izquierdos.

Impresión:
Masa cervical tiroidea según lo descrito, concordante diagnóstico de referencia. Adenopatías paratraqueales superiores, cervicales inferiores y prevasculares.